Tomografía computada de tórax

Descripción de hallazgos:
Vía aérea principal permeable. Bandas atelectásicas derechas. No se observa focos de condensación ni nódulos pulmonares de carácter sospechoso. Leve derrame pleural basal lateral derecho, de morfología biconvexa, con densidad de agua, presenta engrosamiento liso y realce difuso de las hojas pleurales, tiene un espesor máximo de 25 mm. No se observa neumotórax. Grandes vasos mediastínicos permeables y de calibre normal. Corazón de tamaño normal, no se observa derrame pericárdico. Muy pequeña hernia hiatal por deslizamiento. No se observaron adenopatías ni lesiones óseas.

Impresión:
Leve derrame pleural derecho loculado, con cambios de aspecto inflamatorio crónico pleurales asociados.